Tomografía computada de tórax
Hallazgos: Árbol traqueo-bronquial principal permeable, con algunas impactaciones mucosas en la vía aérea periférica. Patrón de atenuación en mosaico asociado a engrosamiento de la pared bronquial difuso. Micronódulos de distribución centrolobulillar en el lóbulo medio y segmento superior de la língula. Algunos quistes aéreos en campo pulmonar derecho, de tamaño menor a 6 mm. No se observan imágenes de condensación. Ascenso del hemidiafragma izquierdo. No se observa derrame pleural. Pericardio sin alteraciones. Corazón de tamaño normal. Grandes vasos mediastínicos de trayecto y calibre normales. Algunos linfonodos paratraqueales inferiores e infracarinales, de tamaño menor a 10 mm. No se observan lesiones óseas infiltrativas. Cambios degenerativos de la columna dorsal. Reservorio de quimioterapia en hemitórax derecho, con extremo del catéter venoso ascendido por la vena yugular derecha.
Impresión: Examen sin evidencias de diseminación intratorácica de primario conocido. Alteración difusa de la vía aérea, de aspecto inflamatorio.